TC de tórax

Descripción de hallazgos:
Árbol tráqueo-bronquial principal permeable. Grandes vasos mediastínicos de trayecto y calibre normal. Engrosamiento focal esofágico inferior, adyacente al hiato esofágico, asimétrico, de hasta 12 mm, que determina un lúmen excéntrico, de aspecto neoplásico. Su densidad es homogénea. La pared externa se observa bien definida, sin signos de invasión de estructuras adyacentes. No se observan adenopatías regionales. No se observan imágenes de condensación. Nódulo de 6 mm en el lóbulo medio. Nódulo de aspecto sólido de 2,5 mm en LSD. No se observa derrame pleural. No se observan linfonodos mediastínicos aumentados de tamaño. Hemangioma del cuerpo vertebral de T12. Pequeño foco esclerótico en la 5 costilla izquierda de aspecto benigno. Enfisema paraseptal con una bula apical derecha de 12mm x 12 mm Aterosclerosis aórtica y calcificación en la arteria coronaria izquierda. Corazón de tamaño normal.

Impresión:
Engrosamiento focal en esofago distal de aspecto neoplásico. Pequeños nódulos pulmonares derechos de naturaleza indeterminada. Ateromatosis aortica y coronaria.